Tomografía computada de tórax
Hallazgos: Traquea y bronquios permeables, de calibre normal. Enfisema pulmonar centrolobulillar y paraseptal moderado. No se observan focos de condensación ni nódulos sospechosos. Focos de aumento atenuación en pirámide lado distribución peribronquial en lóbulos superiores y LII, aspecto inflamatorio. Superficies pleurales normales, sin derrame. Grandes vasos del mediastino de trayecto y calibre conservado. Placas de ateroma complejas en cayado aórtico, aorta descendente y aorta abdominal. aterosclerosis coronaria. Cambios post cirugía de revascularización miocárdica. Corazón levemente aumentado de tamaño de cavidades izquierdas. Adyacente a la pared inferolateral del VI se observa una colección de 5,9 x 2,4 cm, de contornos bien delimitados, que contacta y deforma levemente la pared ventricular. Se encuentra en intima relación con el pericardio a este nivel. La pared ventricular en relación a la colección se observa particularmente adelgazada en la región media. No se observan linfonodos mediastínicos son hiliares aumentados de tamaño. Anastomosis esófago enteral de antecedente al hiato aórtico. Suturas metálicas esternales. Fracturas costales derechas consolidadas y algunas con signos de no unión.
Impresión: Enfisema pulmonar. Focos de vidrio esmerilado peribronquial con aspecto de un compromiso inflamatorio. Colección adyacente a la pared inferolateral del VI. Considerar una rotura contenida.